Hallazgos:
Examen con buena opacificación de la arteria pulmonar y sus ramas. Defectos de llene central en el tercio proximal de la arteria interlobar que se extiende hacia las ramas del lóbulo medio y lóbulo inferior, este último sin identificar flujo distal. También se identifica a izquierda un defecto de llene en la rama para segmento basal posterior del lóbulo inferior izquierdo. Tronco de la arteria pulmonar de 30 mm de diámetro. Leve aumento de tamaño del ventrículo derecho, con relación VD / VI mayor de 1. Leve a moderado derrame pericárdico, que ha aumentado con respecto a estudio previo. Aorta torácica de calibre normal. No se observan adenopatías mediastínicas. Árbol traqueo-bronquial principal permeable. Los focos de condensación ya conocidos en general han aumentado de tamaño. Se han agregado nuevos focos de condensación y opacidades en vidrio esmerilado bilaterales en ambas bases pulmonares, siendo particularmente mayores a derecha. También han aparecido numerosos pequeños focos nodulares cavitados, peribroncovasculares y de localización predominante periférica, con algunos de mayor tamaño de base pleural. Leve derrame pleural derecho. Esqueleto torácico sin lesiones agresivas.

Impresión:
Tromboembolismo pulmonar bilateral central derecho y segmentario izquierdo, de aspecto agudo, con signos sugerentes de sobrecarga ventricular derecha. Algunos de los focos de condensación que se han agregado dado su distribución en relación los sitios de tromboembolismo, pudieran corresponder a infartos. Aumento de los focos de condensación multifocales de aspecto inflamatorio-infeccioso. Nódulos cavitados bilaterales, con el aspecto de émbolos sépticos. Leve derrame pleural derecho y leve a moderado pericárdico.